Tomografía computada de tórax
Hallazgos: Examen técnicamente adecuado, con buena opacificación de la arteria pulmonar y sus ramas. No se observan defectos de llene en el árbol arterial pulmonar compatibles con trombos. Tronco de arteria pulmonar de 35 mm de diámetro. Corazón aumentado tamaño a expensas de crecimiento biauricular, con relación VD/VI menor a 1. Reflujo del medio de contraste al hígado a través de vena cava inferior. Pericardio fino. Ateromatosis del arco aórtico. No se identifican adenopatías mediastínicas. Árbol traqueo-bronquial principal permeable. Tubo traqueal a 13 mm de la carina. Condensación/atelectasia de los segmentos basales de ambos lóbulos inferiores. Bandas atelectásicas en ambos lóbulos superiores. Leve derrame pleural bilateral, mayor derecha. Fracturas de los arcos anteriores de la 3ª a la 8ª costilla derecha y 7ma y 8 va a izquierda, la mayoría de ellas desplazadas.
Impresión: Examen negativo para tromboembolismo pulmonar. Cardiomegalia a expensas de dilatación biauricular. Dilatación del tronco arterial pulmonar. Ateromatosis aórtica. Condensación/atelectasia en ambos lóbulos inferiores, hallazgos no sugerentes de neumonía COVID 19. Leve derrame pleural bilateral. Múltiples fracturas costales bilaterales desplazadas.